Tomografía computada de tórax

Hallazgos:
Examen con adecuada opacificación de la arteria pulmonar y ramas principales. No se identifican defectos de llene en el tronco, ramas principales y segmentarias de la arteria pulmonar. Corazón de tamaño normal, con relación VD-VI menor a uno. Moderado derrame pericárdico. Grandes vasos mediastínicos de calibre conservado, permeables. El tronco de la arteria pulmonar mide 27 mm. No se identifica hematoma intramural, disección aórtica o úlceras penetrantes en aorta torácica. Origen bovino de la arteria carótida común izquierda. Origen diverticular de la subclavia izquierda. Placas de ateroma calcificado en aorta torácica y en ramas supraaórticas. No se identifican linfonodos mediastínicos mayores de 10 mm. Tubo traqueal a 22 mm de la carina. Opacidad en vidrio esmerilado en la periferia del segmento anterior del lóbulo superior izquierdo. Moderado derrame pleural bilateral, asociado a atelectasia pasiva de ambos lóbulos inferiores. Vía venosa yugular derecha con extremo en vena cava superior. No se identifican lesiones óseas destructivas.

Impresión:
Examen negativo para tromboembolismo pulmonar o síndrome aórtico agudo. Moderado derrame pleural bilateral, asociado a atelectasia de ambos lóbulos inferiores. Moderado derrame pericárdico. Opacidad en vidrio esmerilado en el lóbulo superior izquierdo, que puede tener un origen inflamatorio-infeccioso.